DESCRIPCIÓN DE HALLAZGOS:
Tráquea y bronquios principales permeables. Tubo endotraqueal con extremo distal a aproximadamente 3,8 cm de la carina. Opacidades en vidrio esmerilado parchadas bilaterales, de predominio central, asociadas a leve engrosamiento septal bilateral. Enfisema paraseptal bilateral, algo mayor a izquierda. Atelectasia pasiva de los segmentos basales de los lóbulos inferiores y atelectasias lineales en el lóbulo superior izquierdo y língula. Banda retractil del LSI. Derrame pleural bilateral. Grandes vasos mediastínicos de trayecto y calibre normales, con placas de ateroma calcificadas en la aorta. Corazón de tamaño conservado. No se identifica linfonodos mediastínicos aumentados de tamaño. Nódulo hipodenso de 8 mm en el lóbulo tiroideo izquierdo. Sonda enteral con extremo distal infradiafragmático.

IMPRESIÓN DIAGNÓSTICA:
Signos de edema intersticial, enfisema pulmonar. Derrame pleural bilateral. Ateromatosis cálcica aórtica. Nódulo tiroideo izquierdo.